Hallazgos:
Árbol traqueo-bronquial principal permeable. Pulmones hipoinsuflados, con focos de opacidades bibasales de aspecto atelectásicos. Superficies pleurales y pericardio sin alteraciones. Corazón de tamaño normal. Grandes vasos mediastínicos de trayecto y calibre normales. No se observan linfonodos mediastínicos aumentados de tamaño. Fracturas de los arcos costales del cuarto al noveno a derecha, sin desplazamiento significativo.

Impresión:
Fracturas costales a derecha.